Tomografía computada de tórax
Hallazgos: Tráquea y bronquios principales permeables, de paredes engrosadas de forma difusa. Bronquiectasias cilíndricas bilaterales basales, se asocian imágenes de tapones mucosos, nódulos centrolobulillares con morfología en “árbol en brote” y algunos pequeños focos de relleno alveolar periféricos en el lóbulo inferior derecho. Atelectasias segmentarias en lóbulo medio y língula. Nódulos pulmonares sólidos bilaterales de 8 mm en el segmento basal lateral del lóbulo inferior izquierdo (imagen 213), dos contiguos de 4 mm en el mismo segmento (imagen 200), de 5 mm (imagen 216) del segmento basal anteromedial del lóbulo inferior izquierdo y de 4 mm en el segmento lateral del lóbulo medio (150) y en el segmento apical del lóbulo superior derecho (imagen 91). No se identifica derrame pleural ni neumotórax. Corazón de tamaño normal. No se visualiza derrame pericárdico. Grandes vasos mediastínicos de calibre y trayecto conservado. Ateromatosis cálcica de arterias coronarias. No se identifica adenopatías mediastínicas ni hiliares. Esqueleto torácico sin lesiones de aspecto agresivo. Hernia diafragmática anterior con contenido adiposo.
Impresión: Algunas bronquiectasias y signos de bronquiolitis infecciosa bilateral. Nódulos pulmonares sólidos bilaterales de naturaleza indeterminada. Ateromatosis cálcica de arterias coronarias.